TC de tórax
Descripción de hallazgos: Tráquea y bronquios principales permeables. Tubo de drenaje pleural izquierdo que ingresa por el tercer espacio intercostal, con su extremo distal en espacio pleural anterior, a nivel del segmento anterior del LSI. Leve neumotórax izquierdo, de distribución anterior y apical preferente. Bula en el segmento apical del LSD, que mide aproximadamente 21 mm de diámetro. Fina banda parenquimatosa apical del LSD de aspecto residual. No se observan imágenes de condensación ni nódulos mayores de 4 mm. Tampoco de identifica derrame pleural. Corazón de tamaño normal. Pericardio fino. Grandes vasos mediastínicos de trayecto y calibre conservado. No se observan linfonodos mediastínicos aumentados de tamaño. Esqueleto torácico sin lesiones de aspecto agresivo. Leve enfisema de la pared torácica izquierda, en relación a sitio de inserción del tubo pleural.
Impresión: Leve neumotórax izquierdo. Bula apical derecha.